TC de tórax
Hallazgos: Vía aérea principal permeable. El compromiso pulmonar multifocal extenso caracterizado por condensaciones y nódulos de márgenes mal definidos no ha variado significativamente, salvo la aparición opacidades en vidrio esmerilado rodeando las condensaciones de mayor tamaño de los lóbulos superiores y del lóbulo inferior derecho. No ha aparecido derrame pleural. Corazón y vasos del mediastino sin cambios. No han aparecido adenopatías ni lesiones óseas.